Informe de TC de tórax
Hallazgos: Árbol tráqueo-bronquial principal permeable. Grandes vasos mediastínicos de trayecto y calibre normal. Nodulo de 2 mm en el segmento apicoposterior del LSI. Nodulo de 2 mm en el segmento anterior del LSI. Nodulo de 2 mm en el segmento anterior del LSD No se observa derrame pleural. No se observa linfonodos mediastínicos aumentados de tamaño. Corazón de tamaño normal.
Impresión: Pequeños nódulos pulmonares de naturaleza indeterminada.